INFORME DE TC DE TÓRAX
HALLAZGOS: Árbol traqueo-bronquial principal permeable. Fenómenos de impactación mucosa periférica en segmentos basales anterior y posterior del LID y segmento basal lateral del LII. Bronquiectasias y bronquiolectasias en el segmento lateral del LM. Pequeños nódulos distribuidos al azar en ambos pulmones, de hasta 4 mm, algunos de reciente aparición. Nódulo de 5 mm ubicado en el segmento lateral del LM (descrito en estudio previo), sin cambios. Nódulos de 4 mm basal posterior en el lóbulo inferior izquierdo subpleural (imagen 235) y en el segmento anterior de lóbulo superior izquierdo (imagen 111). Bandas densas en ambos segmentos apicales, cicatriciales. Pulmones sin imágenes de condensación. Área focal de enfisema en el segmento superior del LID. Superficies pleurales y pericardio sin alteraciones. Corazón de tamaño normal. Grandes vasos mediastínicos de trayecto y calibre normales. Placas ateromatosas, algunas calcificadas del arco aórtico, aorta descendente, coronarias y tronco braquiocefálico. No se observa linfonodos mediastínicos aumentados de tamaño Reservorio de quimioterapia con extremo distal en vena cava superior. Espondilosis dorsal. Disminución de altura de los cuerpos vertebrales de T11 a L1.
IMPRESIÓN DIAGNÓSTICA: Pequeños nódulos pulmonares bilaterales, algunos no presentes en estudio previo. Bronquiectasias en el lóbulo medio, sin cambios. Ateromatosis aórtica, coronaria y de vasos supra-aórticos.